HALLAZGOS:
Se logra buen contraste de la arteria pulmonar y sus ramas. No se observan defectos de llene en las arterias pulmonares ni en sus ramas segmentarias. Árbol tráqueo-bronquial principal permeable. Engrosamiento bronquial leve bilateral. Grandes vasos mediastínicos de trayecto y calibre normal. La aorta ascendente mide 31 mm, el tronco de la pulmonar mide 30 mm y la aorta descendente 24 mm. Pulmones bien insuflados, sin imágenes de condensación ni nódulos. Se observa un patrón de atenuación en mosaico, sin estigmas de hipertensión pulmonar ni dilatación de arterias bronquiales. Leve derrame pleural bilateral. Algunos linfonodos mediastínicos menores de 10 mm. Cardiomegalia a expensas de cavidades izquierdas, con reflujo de contraste hacia las venas suprahepáticas.

IMPRESIÓN:
Examen negativo para TEP. Cardiomegalia. Derrame pleural leve bilateral. Patrón en mosaico puede corresponder a áreas de redistribución de flujo.